HALLAZGOS:
Secuelas de lobectomía media inferior derecha, se ha absorbido casi totalmente el líquido presente en la cavidad post neumonectomía. No se observa masas pulmonares. Finas opacidades nodulares en árbol en brote focalizadas en la periferia del segmento posterior del lóbulo superior derecho, no evidentes en estudio previo. Pudieran representar fenómenos de impactación mucosa. No observo derrame pleural. No observo adenopatías mediastínicas. Tronco de arteria pulmonar de calibre normal. Corazón de tamaño normal, no observo alteraciones en el pericardio.

IMPRESIÓN:
Control de Tu pulmonar operado, no observo signos de recidiva.